Informe de TC de tórax

Hallazgos:
Vía aérea traqueo-bronqueal principal permeable Nódulo en segmento anterior del LSI (img. 48) de 3 mm. Atelectasias subsegmentarias bibasales. Pequeña imagen quística de 5 mm basal posterior derecha, inespecífica. No se observa derrame pleural. Engrosamiento parietal concéntrico asimétrico del esófago en su tercio medio, que impronta la pared posterior del bronquio fuente izquierdo. También contacta la aurícula izquierda, con un fino plano de clivaje adiposo entre estas estructuras. Corazón de tamaño normal. Grandes vasos mediastínicos de trayecto y calibre normales. El tronco de la arteria pulmonar mide 25 mm y la aorta ascendente mide 32 mm. Calcificaciones en la pared aórtica. Linfonodos subaórticos y periesofágicos de hasta 9 mm de diámetro menor. Linfonodos hiliares de hasta 6 mm, a izquierda con mínimas calcificaciones. Esqueleto torácico sin alteraciones destructivas. Cambios degenerativos en segmentos de columna torácica.

Impresión:
Engrosamiento parietal esofágico de aspecto neoplásico, concordante con diagnóstico de referencia, asociado a adenopatías regionales y con dudoso compromiso del bronquio fuente izquierdo. Pequeño nódulo pulmonar izquierdo de naturaleza indeterminada.